Informe de TC de tórax

Hallazgos:
Examen técnicamente adecuado, con buena opacificación de la arteria pulmonar y sus ramas. No se observan defectos de llene en el árbol arterial pulmonar compatibles con trombos. Tronco de la arteria pulmonar de 26 mm de diámetro. Cámaras cardiacas de tamaño conservado, con relación VD/VI < 1. Placas de ateroma en el tronco y arteria DA proximal que determinan estenosis leve. En el tercio medio de la DA se observa una placa de ateroma calcificada que se proyecta lumen, con estenosis no evaluable. Defecto de llene en la región distal de la orejuela izquierda que sugiere un trombo. Calcificaciones gruesas y engrosamiento de la válvula aórtica. Engrosamiento de la valva anterior de la mitral. Aorta y arteria pulmonar de calibre conservado. Placas de ateroma calcificadas en aorta y troncos supraaórticos. No se observan linfonodos mediastínicos aumentados de tamaño. Vía aérea principal permeable. Opacidades de relleno alveolar y vidrio esmerilado centrolobulillar y peribroncovascular en los segmentos apical y posterior del lóbulo superior derecho y basal anterior del lóbulo inferior izquierdo. También se observa tenue vidrio esmerilado en la región basal del pulmón derecho. Atelectasias subsegmentarias basales izquierdas. Leve derrame pleural bilateral. Pericardio sin alteraciones. Esqueleto torácico sin lesiones traumáticas ni infiltrativas.

Impresión:
Sin hallazgos sugerentes de TEP. Opacidades de relleno alveolar y vidrio esmerilado en el lóbulo superior derecho y lóbulos inferiores que posiblemente están en el contexto de edema. Un compromiso infeccioso impresiona menos probable. Derrame pleural bilateral leve. Ateromatosis aortocoronaria. Valvulopatía aórtica.